Informe de TC de tórax
Descripción de hallazgos: Sospecha de linfoma versus neoplasia pulmonar, pancitopenia en estudio. Hallazgos. Vía aérea principal permeable. Derrame pleural bilateral moderado, con densidad de agua, sin signos de loculación ni nódulos pleurales. Atelectasia parcial de los lóbulos inferiores. Focos de condensación peribroncovasculares en los segmentos posterior del lóbulo superior derecho y apicoposterior de lóbulo superior izquierdo, con leve retracción del parénquima adyacente, rodeados de pequeñas opacidades nodulares centrolobulillares en vidrio esmerilado. Grandes vasos mediastínicos permeables. Extensas placas de ateroma parietales aórticas, varias de superficie irregular. Dilatación sacular del arco aórtico, a este nivel la aorta mide 30 mm de diámetro. Corazón de tamaño aumentado por dilatación del VI. Extensas calcificaciones en arterias coronarias, no se observa derrame pericárdico. Según criterio tamaño no se observaron adenopatías. Acuñamiento y esclerosis del cuerpo vertebral T12, con preservación del muro posterior vertebral. Alteración difusa de la densidad ósea, posiblemente por nefropatía crónica, con secuelas de fracturas costales bilaterales.
Impresión: Moderado derrame pleural bilateral. Focos de condensación y pequeños nódulos centrolobulillares en los lóbulos superiores, que pueden ser de origen inflamatorio o neoplásico. Ateromatosis aortocoronaria extensa, con pequeño aneurisma del arco aórtico. Acuñamiento vertebral dorsal inferior. Dilatación ventricular izquierda.